TC de tórax

Hallazgos:
Árbol tráqueo-bronquial principal permeable. Arteria subclavia derecha aberrante (variante anatómica). Engrosamiento de las paredes bronquiales y bronquiectasias cilíndricas en ambos lóbulos superiores, sumado a densidades centrolobulillares que sugieren patología de la vía aérea pequeña asociada. Calcificaciones pleurales bilaterales, incluyendo ambas pleuras diafragmáticas. Imágenes lineales de aspecto residual en ambos lóbulos superiores. Bandas atelectásicas en lóbulo medio y língula. Condensación peribroncovascular a nivel de la língula. No se observa derrame pleural. No se observan linfonodos mediastínicos aumentados de tamaño. Corazón de tamaño normal. Ateromatosis mixta de aorta. Múltiples lesiones osteolíticas en esqueleto axial y periférico.

Impresión:
Calcificaciones pleurales bilaterales, las que podrían estar en el contexto de una enfermedad pleural relacionada al asbesto. . Ateromatosis aortica. Lesiones óseas múltiples. Considerar entre los diagnósticos diferenciales mieloma múltiple o implantes secundarios.